Informe de TC de tórax
Hallazgos: Vía aérea principal permeable. Traquea de grosor parietal normal. Leve engrosamiento de las paredes bronquiales en los lóbulos inferiores, mayor a izquierda. No se observan imágenes de condensación. Atelectasias subsegmentarias en los lóbulos inferiores, língula y lóbulo medio. Dos nódulos pulmonares de 2 mm en segmentos apical del lóbulo superior derecho y apicoposterior del lóbulo superior izquierdo. No se observa derrame pleural. Grandes vasos mediastínicos de calibre conservado. Corazón de tamaño normal. Linfonodos mediastínicos de tamaño normal.
Impresión: Pequeños nódulos pulmonares bilaterales de naturaleza indeterminada.